TC DE TÓRAX
DESCRIPCIÓN DE HALLAZGOS: Arbol tráqueo bronquial principal permeable. Nódulo sólido de 4 mm en el segmento anterior del LSD (imagen 67). No se observa imágenes de condensación. Superficies pleurales y pericardio sin alteraciones. Aumento de tamaño de las cámaras cardíacas derechas. Grandes vasos mediastínicos de calibre y trayecto normales. Calcificaciones parietales aórticas. No se observa linfonodos mediastínicos aumentados de tamaño. Esqueleto torácico sin evidencias de lesiones traumáticas ni destructivas. Pequeña hernia hiatal por deslizamiento.
IMPRESIÓN: Nódulo pulmonar derecho de naturaleza indeterminada. Ateromatosis aórtica. Cardiomegalia. Pequeña hernia hiatal.